Tomografía computada de tórax

Hallazgos:
Árbol traqueo-bronquial principal permeable. Opacidades reticulares bilaterales de predominio periférico, asociadas a bronquiectasias y bronquiolectasias por tracción, que comprometen todos los segmentos pulmonares, con gradiente ápico-basal y tenue vidrio esmerilado. No se observa nódulos de aspecto sospechoso. Mínimo enfisema pulmonar paraseptal. No se observa derrame pleural. Corazón de tamaño normal. No se observa derrame pericárdico. Falta de representación de la vena yugular interna izquierda, que podría traducir trombosis crónica. Resto de los vasos mediastínicos de trayecto y calibre conservados. Pequeñas adenopatías mediastínicas bilaterales e hiliares derechas de hasta 10 mm. Esqueleto torácico sin lesiones traumáticas infiltrativas.

Impresión:
Enfermedad pulmonar intersticial con fibrosis, consistente con UIP. Pequeñas adenopatías mediastínicas e hiliares derechas.